TC de tórax

Hallazgos:
Adecuada opacificación de la arteria pulmonar y sus ramas, sin identificar imágenes sugerentes de trombos. Corazón de tamaño normal, con adecuada relación de las cámaras ventriculares. Tronco de la arteria pulmonar de calibre conservado, mide 28 mm. Restantes grandes vasos mediastínicos de calibre y trayecto conservados. No se identifica derrame pleural ni pericárdico. Árbol traqueo-bronquial principal permeable. No se identifica imágenes de condensación ni nódulos sospechosos mayores de 5mm. Adenopatía para-aórtica de 10 mm. Adenopatías hiliares bilaterales, con una de mayor tamaño en el hilio izquierdo de 18 x 25mm. Hernia hiatal. Esqueleto torácico sin lesiones infiltrativas.

Impresión:
Examen sin evidencia tromboembolismo pulmonar. Adenopatías paraaórtica e hiliares bilaterales de naturaleza indeterminada.